Tomografía computada de tórax
Hallazgos: Finas bandas atelectásicas en los lóbulos inferiores. Nódulo de 3 mm de diámetro en el segmento superior del lóbulo inferior derecho. Nódulo periférico de 2 mm de diámetro en el segmento apical del lóbulo superior derecho. Nódulo de 2 mm de diámetro en el segmento apical del lóbulo superior izquierdo. Este último impresiona corresponder a impactacion mucosa de vía área pequeña. El árbol tráqueo bronquial principal se observa permeable. Las estructuras mediastínicas no presentan alteraciones. No se observa linfonodos mediastínicos aumentados de tamaño. Cámaras cardiacas de tamaño normal.
Impresión: Pequeños nódulos pulmonares de naturaleza indeterminada en los segmentos pulmonares mencionados.